Descripción de hallazgos:
En el parénquima pulmonar se observan varios quistes de pared fina, de hasta 7 mm de diámetro, que no presentan cambios al comparar con estudio previo. No han aparecido otros quistes pulmonares. Han disminuido significativamente pequeños nódulos centrolobulillares visibles en estudio anterior. No se observan focos de condensación, zonas de atrapamiento aéreo ni enfermedad intersticial. Grandes vasos de calibre y configuración normal. Ateromatosis aórtica. Corazón de tamaño normal. No se observan linfonodos mediastínicos aumentados de tamaño.

Impresión:
Quistes pulmonares sin cambios al comparar con estudio previo de Enero del 2010.